TC de tórax
Descripción de hallazgos: Tráquea y bronquios principales permeables. No se observa focos de condensación. Se observa un aumento del número y tamaño de los nódulos pulmonares sólidos bilaterales conocidos, a modo de ejemplo el nódulo adyacente a la cisura mayor derecha (imagen 87) mide 14 mm y en examen previo 8 mm. Otro nódulo en el lóbulo superior derecho, adyacente la cisura, que medía 10 mm, actualmente mide 14 mm (imagen 104) El ganglio paratraqueal derecho mide 10 mm en este control. Derrame pleural marginal derecho. Grandes vasos mediastínicos permeables y de calibre normal. Cámaras cardíacas de tamaño normal. Calcificación en el anillo mitral. Reservorio en región pectoral derecha con catéter con extremo distal insinuado en vena cava superior. Esqueleto torácico sin lesiones infiltrativas.
Impresión diagnóstica: Signos de progresión de la enfermedad metastásica caracterizados por aumento de número y tamaño de los nódulos pulmonares. Ganglio paratraqueal derecho levemente aumentado de tamaño. Mínimo derrame pleural derecho.